TC DE TÓRAX
HALLAZGOS: Árbol traqueo-bronquial permeable. No observo nódulos pulmonares de aspecto sospechoso. No observo focos de condensación. Superficie pleural y pericardio sin alteraciones. Corazón de tamaño comentado, por dilatación de las aurículas. Calcificaciones coronarias y signos de revascularización miocárdica. Tronco de la arteria pulmonar mide 30 mm. Resto de grandes vasos de trayecto y calibre normal. Ateromatosis parcialmente calcificada de la aorta. No observo linfonodos mediastínicos mayores a 10 mm. Esqueleto torácico sin lesiones óseas destructivas. Espondilosis dorsal con nódulos de schmorl. Glándula tiroides aumentada de tamaño, especialmente el lóbulo derecho, con nódulos bilaterales. Alambres de cerclaje de esternotomía indemnes. Signos de mastectomía izquierda.
IMPRESIÓN: Sin evidencia de diseminación torácica. Ateromatosis aorto-coronaria. Bocio nodular. Cardiomegalia.